Tomografía computada de tórax

Hallazgos:
Tráquea y bronquios principales permeables. Pulmones adecuadamente insuflados, sin imagen de condensación. Pequeños nódulos pulmonares calcificados de 2 mm en lóbulos superiores, benignos. No se observa nódulos mayores de 5 mm. Superficies pleurales y pericardio sin alteraciones. Corazón de tamaño normal. Grandes vasos mediastínicos de trayecto y calibre conservado. No se identifica linfonodos mediastínicos aumentado de tamaño. En el mediastino anterior se aprecia tejido tímico con aspecto de hiperplasia. Lesiones escleróticas de aspecto no agresivo en el cuarto arco costal lateral derecho, segundo arco costal anterior izquierdo y séptimo arco costal lateral izquierdo, posiblemente focos de enostosis.

Impresión diagnóstica:
Sin evidencia de diseminación secundaria.